TOMOGRAFÍA COMPUTADA DE TÓRAX
HALLAZGOS: Persiste el discreto aumento de grosor de las paredes bronquiales y las densidades centrolobulillares en los lóbulos superiores. Los pequeños nódulos en el lóbulo superior derecho y lóbulo inferior derecho no presentan cambios (imagen 130,182). El nódulo del lóbulo superior izquierdo ha desaparecido. Persiste la atelectasia del lóbulo medio. La condensación que comprometía principalmente el segmento lateral ha desaparecido, observándose actualmente condensación del segmento medial. El bronquio lobar permanece permeable. Corazón de tamaño normal. Leve derrame pericárdico, sin cambios. Grandes vasos mediastínicos de trayecto y calibre normales. Placas ateromatosas calcificadas en aorta. Escasas calcificaciones en el plano valvular aórtico No se observan linfonodos mediastínicos aumentados de tamaño. Tiroides aumentado de tamaño, con extensión al mediastino y con algunos nódulos hipodensos, sin cambios. Cálculo vesicular parcialmente calcificado. Contorno nodular en la unión de cuerpo y cola del páncreas.
IMPRESIÓN DIAGNÓSTICA: Atelectasia del lóbulo medio con migración del foco de condensación de acuerdo a lo descrito. Densidades centrolobulillares compatibles con bronquiolitis respiratoria asociada a hábito tabáquico. Pequeños nódulos pulmonares indeterminados, estables en tamaño y desaparición del nódulo de lóbulo superior izquierdo. Ateromatosis aórtica y esclerosis calcificada leve de la válvula aórtica. Bocio intratorácico.